TC de tórax

Hallazgos:
Árbol traqueo-bronquial principal permeable. Pulmones adecuadamente insuflados, sin imágenes de condensación ni nódulos sospechosos. Atelectasias subsegmentarias bibasales. No se identifica derrame pleural. Corazón de tamaño normal. pericardio sin alteraciones. Grandes vasos mediastínicos de trayecto y calibre normales. Linfonodos mediastínicos aumentados en número, todos menores a 10 mm. Linfonodos axilares prominentes. Esqueleto torácico sin lesiones traumáticas ni infiltrativas evidentes. Imágenes escleróticas en el cuerpo vertebral de T7 y T3, sugerentes de focos de enostosis.

Impresión:
Examen sin hallazgos de significado patológico.